TOMOGRAFÍA COMPUTADA DE TÓRAX

HALLAZGOS:
Árbol traqueobronquial permeable. Engrosamiento de las paredes bronquiales y algunas calcificaciones bronquiales. Se ha hecho evidente una imagen nodular hipodensa endoluminal en el bronquio para la língula, que ocupa casi completamente el diámetro del lumen. Los bronquios segmentarios distales se encuentran permeables, con algunos fenómenos de impactación mucosa. Tambien se observa una imagen nodular de 3 mm dependiente de la pared anterior del bronquio fuente derecho. Foco de condensación periférico lingular sin cambios significativos. Bandas atelectasicas en segmento medial de lobulo medio. Opacidades en vidrio esmerilado e irregulares y micronodulares periféricas en segmento apical y posterior del lobulo superior derecho, sin cambios. Nódulo sólido ubicados en segmento apicoposterior del lóbulo superior izquierdo (5 mm), sin modificaciones. Corazón de tamaño normal. Grandes vasos mediastínicos de trayecto y calibre normales. Calcificaciones parietales aórticas y de arterias coronarias . No se observa adenopatías mediastínicas. Secuelas de fracturas costales desde el 3º al 11º arcos costales izquierdos, varias dobles, sin cambios. Signos de fractura antigua del 2do arco costal anterior derecho.

IMPRESIÓN:
Nódulo endoluminal en bronquio lingular de naturaleza indeterminada, pudiera corresponder a secreciones o a lesión sólida. Se sugiere estudio dirigido. Resto del estudio sin variaciones.